HALLAZGOS:
Aorta torácica permeable, de calibre y trayecto conservados en todos sus segmentos. Escasas placas de ateroma calcificadas en el arco aórtico. No se observa flap de disección ni hematoma parietal. Medidas de la aorta torácica: - Plano valvular aórtico: 26 x 31 mm. - Porción sinusal: 42 x 43 x 46 mm. - Unión sino-tubular: 36 x 37 mm. - Aorta ascendente proximal: 38 x 39 mm. - Aorta ascendente distal: 36 x 38 mm. - Arco aórtico transverso: 34 x 36 mm. - Arco aórtico distal: 33 x 34 mm. - Istmo: 29 x 30 mm. - Aorta descendente: 28 x 29 mm. - Aorta a nivel del diafragma: 27 x 27 mm. Troncos supraaórticos permeables. Placa de ateroma mixta en el origen de la arteria subclavia izquierda que determina estenosis menor al 30%. Emergencia normal de las arterias coronarias, la izquierda alta. Tronco de la arteria pulmonar dilatado, mide 31 mm de diámetro. No se identifican trombos en sus ramas principales. Corazón con dilatación del VI, con diámetro diastólico final de 55 mm, no se observa derrame pericárdico. Aumento de grosor de la pared del Vi hasta 13 mm en el septo. Linfonodos mediastínicos, hiliares y axilares de tamaño normal. Superficies pleurales sin alteraciones. Árbol traqueo-bronquial principal permeable. Pulmones sin imágenes de condensación ni nódulos sospechosos. Esqueleto torácico sin lesiones traumáticas ni infiltrativas evidentes. Hemangiomas en múltiples cuerpos vertebrales dorso-lumbares. Músculo esternalis derecho, como variante anatómica. Pequeña hernia hiatal por deslizamiento. El pericardio contacta la tabla interna del esternón a nivel del cuerpo distal y apófisis xifoides.

IMPRESIÓN:
Dilatación de la porción sinusal de la raíz aórtica. Leve dilatación e hipertrofia del VI. Ateromatosis aórtica y de vasos supraaórticos. Leve dilatación del tronco de la arteria pulmonar.